TC de tórax

Descripción de hallazgos:
Árbol traqueobronquial principal permeable. No se observa imágenes de condensación. Leve enfisema pulmonar paraseptal. Nodulillos centrolobulillares periféricos en vidrio esmerilado menores de 3 mm. No se observa nódulos de carácter sospechoso. Superficies pleurales y pericardio sin alteraciones. Corazón de tamaño normal. Grandes vasos mediastínicos de calibre y trayecto conservado. Escasas calcificaciones parietales aórticas. No se observa adenopatías mediastínicas. Múltiples lesiones osteolíticas redondeadas en columna dorsolumbar, esternón y escápulas. No se observa fracturas. Calcificaciones puntiformes mamarias.

Impresión:
Lesiones osteolíticas en el esqueleto axial, que podrían estar en contexto de sospecha diagnóstica. Leve enfisema pulmonar. Ateromatosis aórtica.